INFORME DE TC DE TÓRAX

DESCRIPCIÓN DE HALLAZGOS:
Arbol traqueobronquial principal y sus ramas permeables. No se identifican focos de condensación evidentes. En el hemitórax derecho se identifican los siguientes nódulos: - Segmento basal anterior del lóbulo superior derecho nódulo de 2,4 mm. - En el aspecto inferior del segmento anterior del lóbulo superior derecho se identifican tres nódulos de 6, 4 y 3,8 mm de diámetro mayor. - En el segmento lateral del lóbulo medio nódulo alargado de 4,8 mm. - Otro nódulo en el segmento lateral del lóbulo medio de 3,4 mm. - En el segmento superior del lóbulo inferior derecho nódulo de 4,6 mm alargado. En el pulmón izquierdo se identifican nódulos - Segmento superior del lóbulo inferior izquierdo que mide 2,7 mm. - Segmento basal lateral se identifica nódulo pequeño de 2 mm. Corazón de tamaño normal, no se observa derrame pleural ni derrame pericárdico. No hay signos de neumotórax. No se observan linfonodos aumentados de tamaño mediastínicos.

IMPRESIÓN:
Nódulos pulmonares bilaterales, de naturaleza indeterminada. Se sugiere controlar.